TC de tórax
Descripción de hallazgos: Examen técnicamente adecuado, con buena opacificación de la arteria pulmonar y sus ramas. Persisten defectos de llene con leve dilatación de las ramas arteriales pulmonares que comprometen los segmentos basal medial, basal lateral, basal posterior y apical del LID, para el segmento medial del lóbulo medio y segmento superior del LSD. Además se identifican de defectos de llene en las ramas del segmento basal del LII y língula, que en el estudio previo no eran visibles. Tronco de la arteria pulmonar de 26 mm de diámetro. Cámaras cardiacas de tamaño conservado, con relación VD/VI < 1. Grandes vasos mediastínicos sin alteraciones. Placas calcificadas aórticas y en vasos supraaórticos. Calcificaciones en vasos coronarios izquierdos. No se observan linfonodos mediastínicos aumentados de tamaño. Superficies pleurales y pericardio sin alteraciones. Árbol traqueo-bronquial principal permeable. No se observan imágenes de condensación. Aumento de tamaño y aparición de nuevos nódulos pulmonares sólidos en ambos campos pulmonares, los de mayor tamaño en la língula, de 6,7 mm, previo 6 mm (imagen 186) y en el segmento lateral del lóbulo medio de 6,4 mm, previo 5,6 (imagen 199). Esqueleto torácico sin lesiones traumáticas ni infiltrativas evidentes. Nódulos tiroideos calcificados, sin cambios. Reservorio de quimioterapia en región pectoral derecha con extremo distal insinuado en la aurícula derecha. Aumento de tamaño de las lesiones focales hepáticas, de hasta 10 cm.
Impresión: Tromboembolismo pulmonar subsegmentario bilateral de aspecto reciente, con mayor numero de ramas arteriales pulmonares comprometidas, sin signos de sobrecarga cardiaca. Aumento de tamaño y aparición de nuevos nódulos pulmonares bilaterales. Aumento de tamaño de las lesiones hepáticas. Ateromatosis aortocoronaria y de vasos supraaórticos. Nódulos tiroideos, sin cambios.